TC DE TÓRAX

DESCRIPCIÓN DE HALLAZGOS:
Se compara con Tac previo del 26 Julio del 2010. Han disminuido en forma significativa las opacidades en vidrio esmerilado. Persiste el compromiso reticular de distribución predominantemente cortical en ambos lóbulos inferiores, língula y lóbulo medio con bronquiectasias por tracción asociadas, lo que sugieren algún grado de fibrosis. No se observa panalización. No se observa foco de condensación. Nódulo de 6 mm de diámetro en el segmento anterior del lóbulo superior derecho y segmento lateral del lobulo medio. Nódulo de 4 mm de diámetro en el segmento superior del lóbulo inferior derecho. No se observa derrame pleural. El árbol traqueo bronquial principal se observa permeable. Cámara cardiaca de tamaño normal. Calcificaciones parietales aórticas y en arterias coronarias. Linfonodos en mediastino medio discretamente aumentado de tamaño, sin cambios con respecto a tomografía previa.

IMPRESIÓN DIAGNÓSTICA:
Pequeños nodulos pulmonares de naturaleza indeterminada.